Tomografía computada de tórax
Descripción de hallazgos: Árbol traqueo-bronquial principal permeable. Pequeño traqueocele. Disminución de volumen de lóbulo superior derecho y medio, asociado a alteración de la arquitectura, caracterizado por bandas parenquimatosas densas, bronquiectasias, áreas calcificadas y una bronquiectasia quística de 32 mm. Nódulos en lóbulo superior derecho de hasta 8 mm. Nódulos de 3 mm en el LID (imagen 77 y 79). Nódulo de 2 mm en língula (imagen 82). Nódulos de hasta 3 mm LII (imágenes 101,113 y 105). Nódulo de 5 mm en el segmento basal lateral del LII (imagen 89). Bandas atelectásicas en lóbulos inferiores, mayor a derecha. Enfisema centrolobulillar leve. Superficies pleurales y pericardio sin alteraciones. Corazón de tamaño normal. Grandes vasos mediastínicos de trayecto y calibre normales. Leve ateromatosis aórtica. No se observan linfonodos mediastínicos aumentados de tamaño. Esqueleto torácico sin lesiones traumáticas ni infiltrativas evidentes. En imágenes de abdomen superior se observa lesión de aspecto quístico de 29 mm en el segmento IV del hígado.
Impresión diagnóstica: Bronquiectasias, una de ellas quística, y cambios de aspecto cicatricial en lóbulo superior derecho y medio, posiblemente secuelas de tuberculosis. Nódulos pulmonares de naturaleza indeterminada. Mínimo enfisema pulmonar. Leve ateromatosis aórtica. Lesión focal hepática de aspecto quístico.